Hallazgos: Acentuado cambios ateromatosos de la aorta torácica. Caracterizado por placas parcialmente calcificadas, de superficie marcadamente irregular, que comprometen el arco y segmento descendente, no observando úlcera penentrante, ni evidencias de disección. En cuanto los troncos supraaórticos esto presentan un origen convencional y son permeables, sin cambios ateromatosos relevantes en sus segmentos proximales. Arteria mamarias internas permeables. La raíz aórtica presenta un diámetros aproximados de: Anillo: 27 mm. Senos: 27 mm. Unión seno tubular: 26 mm. La aorta ascendente tubular mide 35 mm. Tráquea y bronquios principales permeables. Pulmones regularmente insuflados, sin presentar focos de consolidación. No hay adenopatías o masas mediastínicas. Arterias coronarias moderadamente calcificadas.
Impresión: Acentuados cambios ateromatosos de la aorta torácica con placas de alto riesgo en arco y segmento descendente. Ateromatosis coronaria.